TC de tórax

Descripción de hallazgos:
Árbol traqueo-bronquial principal permeable. Discretas bronquiolectasias para el segmento anterior del LSI y para lóbulos inferiores. No se observa imágenes de condensación. Persiste nódulo sólido de 4 mm en segmento basal lateral del lóbulo inferior izquierdo (imagen 244), sin cambios. No han aparecido otros nódulos. Cisura accesoria en lóbulo superior derecho, como variante anatómica. Bandas atelectásicas bibasales. Superficies pleurales sin alteraciones. Corazón de tamaño normal. No se observa derrame pericárdico. Grandes vasos mediastínicos de trayecto y calibre normales. No se observa adenopatías mediastínicas, hiliares ni axilares. Reservorio de QMT subcutáneo en región pectoral derecha, con extremo distal del catéter insinuado en aurícula derecha. No se observa lesiones óseas traumáticas ni infiltrativas.

Impresión:
Nódulo sólido del lóbulo inferior izquierdo, sin cambios.